Tomografía computada de tórax
Hallazgos: Árbol tráqueo-bronquial principal permeable. Se observa tubo endotraqueal a menos de 2 cm de la carina. Grandes vasos mediastínicos de trayecto y calibre normal. Línea venosa yugular derecha con su extremo distal en vena cava superior. Persiste derrame pleural bilateral tabicado, de leve menor cuantía que en examen previo a derecha, pero con discreto mayor engrosamiento y realce pleural a izquierda. Condensaciones pulmonares bilaterales, de mayor tamaño a derecha.. Se observan dos tubos pleurales a derecha, los que se encuentran en posición posterior y extrepleural, asociado a un hematoma extrapleural con espesor aproximado de 5 cm., que se extiende a la pared torácica lateral derecha. Colecciones paracardiacas anteriores y prevertebral, de menor tamaño y con pared mas definida que en examen previo. Linfonodos mediastínicos aumentados de tamaño. Corazón de tamaño normal, con leve derrame pericárdico. Sonda enteral avanzado hasta el abdomen.
Impresión: Derrame pleural bilateral tabicado, con las características antes descritas. Tubos pleurales derechos (2) en posición extrapleural posterior, asociado a hematoma extrapleural y de la pared torácica adyacente. Condensaciones pulmonares bilaterales de mayor cuantía que en examen previo. Colecciones mediastínicas de leve menor tamaño. Leve derrame pericárdico.